DESCRIPCIÓN DE HALLAZGOS: Se cuenta con examen previo del 06/10/2010 para comparar. Masa hiliar derecha sin cambios en su diámetro máximo transversal, pero con disminución de su diámetro anteroposterior. Esto queda de manifiesto en su polo superior, donde se aprecia repermeabilización del bronquio lobar superior derecho y sus ramas segmentarias. Presenta extensión hacia la arteria interlobar y la vena superior derecha con extensión a aurícula izquierda, de similares de características. Persiste el compromiso intersticial difuso con elementos de fibrosis sin cambios significativos. Persiste adenopatía mediastínica prevascular de 23 mm, de similares características que en examen previo. No se observa derrame pleural.
IMPRESIÓN: Masa hiliar derecha con invasión de arteria interlobar vena pulmonar superior y aurícula izquierda de menor tamaño . Los signos de invasión de la arteria interlobar, vena pulmonar y aurícula no presentan cambios.